Hallazgos: Vía aérea permeable. Se han resuelto casi completamente los signos del compromiso inflamatorio del lóbulo medio. Se ha hecho evidente la presencia de bronquiectasias principalmente en el segmento medial, algunas con secreciones en su interior, asociados bandas atelectásicas. En el resto del parénquima no se observan focos de condensación o signos inflamatorios de la vía aérea distal. Quiste pulmonar de 6 mm en el segmento anterior del LID. Superficies pleurales y pericardio sin alteraciones. Corazón de tamaño normal. Grandes vasos mediastínicos de calibre conservado. No se observan linfonodos mediastínicos aumentados de tamaño. Esqueleto torácico sin lesiones de aspecto agresivo. Nódulo tiroideo derecho.
Impresión diagnóstica: Resolución de los signos de un compromiso inflamatorio-infeccioso en el lóbulo medio. Bronquiectasias en el lóbulo medio.